Tomografía computada de tórax
Descripción de hallazgos: Traquea y bronquios principales permeables y de calibre normal. Ascenso del hemidiafragma izquierdo, sin evidencia de lesiones intraabdominales, con el aspecto de una parálisis frénica. Nódulo de 5 mm en el segmento anterior del lóbulo superior derecho. Nódulo de 3 mm en el segmento superior del lóbulo inferior derecho. Nódulo calcificado en el lóbulo inferior izquierdo. No se observan focos de condensación. Superficies pleurales normales. En el mediastino los grandes vasos presentan configuración y calibre conservado. Ateromatosis de arterias coronarias. Corazón de tamaño normal. En el mediastino anterior, levemente lateralizado a izquierda y por delante del arco aórtico se observa una lesión quística, de pared parcialmente calcificada, que mide 4,7 x 4,0 cm en los diámetros céfalo-caudal y transversal, respectivamente. Esta lesión presenta tabiques finos en su interior y en su mayoría es homogénea con una densidad de 20 UH. Con uso de contraste endovenoso no se observan cambios en los cortes tardios. No se observan linfonodos hiliares o mediastínicos aumentados de tamaño. Glándulas suprarrenales normales.
Impresión: Lesión quística del mediastino anterior con calcificación parcial de su pared que puede corresponder a un hematoma antiguo calcificado, quiste hidatídico o un quiste dermoides. Pequeños nódulos pulmonares derechos de naturaleza indeterminada. Parálisis diafragmática izquierda. Ateromatosis de arterias coronarias.